INFORME DE TC DE TÓRAX
HALLAZGOS: Examen técnicamente adecuado, con buena opacificación de la arteria pulmonar y sus ramas. No se observan defectos de llene en el árbol arterial pulmonar compatibles con trombos. Tronco de la arteria pulmonar de 24mm de diámetro, sin embargo las ramas derecha e izquierda se observan algo dilatadas, lo que puede estar en contexto de algún grado de hipertensión pulmonar. Cámaras cardiacas de tamaño conservado, con relación VD/VI < 1. Grandes vasos mediastínicos sin alteraciones. No se observan linfonodos mediastínicos aumentados de tamaño. No se observa derrame pleural ni pericárdico Árbol traqueo-bronquial principal permeable. Enfisema centrolobulillar de predominio en lóbulo medio y lóbulos superiores. En los segmentos basales del lóbulo inferior derecho, se observa un No se observan focos de condensación. Nódulo periférico poligonal en el lóbulo superior izquierdo, de aspecto benigno, que puede corresponder a un linfonodo. Nódulo pulmonar en el segmento basal posterior izquierdo, de 4mm, de aspecto indeterminado.
IMPRESIÓN: Examen sin evidencias de tromboembolismo pulmonar. Moderado enfisema pulmonar centrolobulillar. Patrón en árbol en brote en base pulmonar derecha, sugerentes de una bronquiolitis de origen inflamatoria infecciosa como primera posibilidad. Nódulo pulmonar izquierdo de aspecto indeterminado.